TC de tórax
Hallazgos: Árbol traqueo-bronquial principal permeable. Atelectasia subsegmentaria basal derecha. No se observa focos de condensación. Opacidad focal del segmento apical de LSI (im 30), y nódulos del segmento apical del LID (im 83) y del segmento apicoposterior del LII (im 56), sin cambios. Se ha hecho evidente un nódulo de 4 mm. en el segmento apico-posterior del LSI (im 46). A derecha se observa otro nódulo de 2-3 mm (imagen 58). Superficies pleurales y pericardio sin alteraciones. No se observa derrame pleural. Grandes vasos mediastínicos permeables y de calibre normal. Mínima ateromatosis aórtica. Corazón de tamaño normal. Linfonodos mediastínicos de mayor tamaño, en particular dos adenopatías paraesofágicas inferiores de 14 mm y 7 mm (antes medían 8 mm y 5 mm), otro linfonodo subcarinal actualmente mide 12 mm de diámetro menor (antes 8 mm) y un linfonodo paracardiaco derecho de 7 mm (antes 5 mm). Adenopatías cervicales inferiores izquierdas sin cambios. Reservorio subcutáneo pectoral izquierdo con catéter con extremo distal en VCS. Esqueleto torácico sin lesiones destructivas.
Impresión: Estabilidad de los nódulos pulmonares conocidos. Nódulo en el segmento ápico-posterior de LSI que no era evidente en estudios previos. Adenopatías mediastínicas de mayor tamaño.